Informe de TC de tórax
Descripción de hallazgos: Examen técnicamente adecuado, con buena opacificación de la arteria pulmonar y sus ramas. No se observan defectos de llene en el árbol arterial pulmonar compatibles con trombos. Tronco de la arteria pulmonar de aproximadamente 27 mm de diámetro. Cámaras cardiacas de tamaño conservado, con relación VD/VI < 1. Grandes vasos mediastínicos sin alteraciones. Catéter venoso subclavio izquierdo con extremo distal en vena cava superior. Vía aérea principal permeable. Ha disminuido el engrosamiento septal liso bilateral, con persistencia de algunas opacidades mal definidas en vidrio esmerilado de predominio en el lóbulo superior derecho. Disminución parcial de las atelectasias del lóbulo medio y de ambos lóbulos inferiores. No se observa imágenes de condensación ni nódulos sospechosos. Resolución del derrame pleural izquierdo con persistencia del derrame pleural derecho leve, de menor magnitud con respecto a estudio previo. Pericardio sin alteraciones. Corazón de tamaño normal. No se observa linfonodos mediastínicos aumentados de tamaño. Se ha retirado la sonda enteral visible en estudio previo. Esqueleto torácico sin lesiones traumáticas ni infiltrativas evidentes.
Impresión: Examen sin evidencia de tromboembolismo pulmonar. Disminución de los signos de edema pulmonar y de las atelectasias del lóbulo medio y de ambos lóbulos inferiores, presentes en estudio previo. Resolución del derrame pleural izquierdo y disminución del derrame pleural derecho, actualmente de leve cuantía.